Informe de TC de tórax

Hallazgos:
Tráquea y bronquios permeables, de calibre conservado. Bandas atelectásicas en el pulmón derecho. Condensación atelectásica en segmentos basales del lóbulo inferior izquierdo y leve derrame pleural. En el territorio vascular pulmonar no se observan defectos de llene que sugieran tromboembolismo. El tronco de la arteria pulmonar principal mide 34 mm. Corazón aumentado de tamaño. Prótesis valvular mitral. Pericardio sin alteraciones. Grandes vasos sistémicos de calibre conservado. No se observan colecciones en el mediastino. Suturas metálicas esternales. Linfonodos hiliares y mediastínicos sin alteraciones.

Impresión:
Examen negativo para tromboembolismo pulmonar. Bandas atelectásicas del pulmón derecho. Condensación atelectásica en segmentos basales en el lóbulo inferior asociado a derrame pleural. Cambios post quirúrgicos de reemplazo valvular mitral. Aumento de calibre del tronco de la arteria pulmonar.